TC DE TÓRAX

HALLAZGOS:
Se aprecia completa desaparición de las opacidades pulmonares centrolobulillares descritas en control previo. El árbol traqueobronquial principal se observa permeable. Las estructuras vasculares mediastínicas no presentan alteraciones. Silueta cardíaca discretamente aumentada de tamaño. No se observa derrame pericárdico. No se observa derrame pleural. No observo septos engrosados.